Hallazgos:
Vía aérea principal permeable. No se observa focos de condensación ni nódulos pulmonares mayores de 4 mm. No se observa derrame pleural. Grandes vasos mediastínicos permeables. Calcificaciones parietales aórticas. Aumento de tamaño de la aurícula izquierda. Calcificaciones en el plano valvular aórtico. No se observan linfonodos mediastínicos aumentados de tamaño. No se observa adenopatías axilares. Pequeñas hernias diafragmáticas posteriores bilaterales con contenido adiposo. No se visualiza la glándula tiroides. Esqueleto torácico sin lesiones destructivas.

Impresión diagnóstica:
Examen sin evidencia de recidiva o diseminación de enfermedad de base.